ANTECEDENTES CLÍNICOS: Preoperatorio cirugía cardíaca, SCA s/SDSTcardiopatía coronaria, enfermedad severa de dos vasos.
HALLAZGOS: Vía aérea principal permeable. No se observa focos de condensación ni nódulos pulmonares de aspecto sospechoso. Superficies pleurales lisas, sin derrame. Grandes vasos mediastínicos de calibre normal. No se observa calcificaciones en la aorta ascendente. Corazón de tamaño aumentado por discreta dilatación del VI. Extensas calcificaciones en la arteria coronaria DA proximal y medía. Stent en la arteria CD proximal. No se observa derrame pericárdico. No se identificaron adenopatías. Sin lesiones óseas de carácter agresivo. Hernia hiatal por deslizamiento, con contenido adiposo. Disminución difusa de la densidad hepática, compatible con esteatosis.
IMPRESIÓN: Ateromatosis coronaria. Hernia hiatal.